TC DE TÓRAX
DESCRIPCIÓN DE HALLAZGOS: Árbol traqueo bronquial principal permeable. No se observan imágenes de condensación ni nódulos de aspectos sospechosos. Pequeño nódulo calcificado en el segmento anterior del lóbulo medio de 4 mm., benigno. Corazón de tamaño normal. No se observa derrame pericárdico. Grandes vasos mediastínicos son de trayecto y calibre normales. No se observan linfonodos mediastínicos aumentados de tamaño. Pequeño nódulo hipodenso de 4 mm en el lóbulo tiroideo izquierdo. No se observa derrame pleural. Esqueleto torácico sin evidencias de lesiones destructivas. Reservorio de catéter de quimioterapia en el espesor de la pared torácica superior izquierda, con extremo distal en vena cava superior.
IMPRESIÓN: Examen sin evidencias de diseminación intratorácica de primario conocido. Nódulo tiroideo izquierdo.